Descripción de hallazgos:
Tráquea y bronquios principales permeables. No se observa focos de consolidación. Dos nódulos de 3 mm en el segmento anterior del lóbulo superior derecho. Nódulo de 4 mm en el segmento superior del lóbulo inferior derecho. Dos nódulos en el segmento basal anterior del lóbulo inferior derecho, el mayor de 3 mm y dos hasta de 3 mm en el segmento basal lateral del lóbulo inferior derecho. Nódulo de 3 mm en el segmento superior del lóbulo inferior izquierdo. Nódulo de 3 mm en el segmento basal posterior del lóbulo inferior izquierdo. Nódulos menores a 3 mm subpleurales izquierdos. No se observa derrame pleural. Grandes vasos mediastínicos de calibre y trayecto normales. Corazón de tamaño normal. En el mediastino anterior timo prominente, sin nódulos, impresiona normal para la edad.

Impresión:
Nódulos pulmonares bilaterales de naturaleza indeterminada.